Informe de TC de tórax
Hallazgos: Tubo endotraqueal bien situado. Árbol tráqueo-bronquial principal permeable. Grandes vasos mediastínicos de trayecto y calibre normales. Condensación y atelectasia lobar inferior bilateral. Mínimo derrame pleural bilateral. Voluminosas adenopatías mediastínicas e hiliares bilaterales. Corazón de tamaño normal. Estructuras vasculares serpinginosas en torno a esofago en tercio inferior.
Impresión: Atelectasia y condensación lobar bibasal Adenopatías mediastínicas e hiliares. Varices esofagicas.